TC de tórax

Hallazgos:
Vía aérea principal permeable. No se observa foco de condensación ni nódulos pulmonares. Dos pequeños quistes aéreos de pared fina en el pulmón derecho, inespecíficos. No se identifica derrame pleural. Grandes vasos mediastínicos permeables y de calibre normal. Corazón de tamaño normal, no se observa derrame pericárdico. Calcificaciones en los velos de la válvula aórtica. Linfonodos mediastínicos de tamaño normal. Esófago distal dilatado, presenta una lesión de partes blandas de morfología polipoidea dependiente de la pared lateral izquierda, de 6 mm. Pequeña discontinuidad en la cortical externa del cuarto arco costal anterior derecho, pudiera ser secuelar traumática. No se observa lesiones óseas de aspecto agresivo. Signos de daño hepático crónico con dos lesiones focales de 13 y 39 mm en los segmentos VI y VII y marcadores de hipertensión portal, caracterizados por esplenomegalia y circulación colateral periesplénica y perigástrica. Trombo parcial de aspecto crónico en la confluencia espleno-mesentérica, que se extiende hasta la vena porta principal, de aproximadamente 28 mm de longitud. Leve aumento de atenuación del tejido adiposo del mesenterio.

Impresión:
Sin evidencias de diseminación torácica. Pequeña lesión polipoidea de partes blandas en tercio distal esofágico, se sugiere estudio dirigido. Daño hepático crónico con dos lesiones focales y signos de hipertensión portal. Trombo parcial de aspecto crónico en confluencia espleno-mesentérica y vena porta principal.